TC DE TÓRAX
HALLAZGOS: Árbol traqueo-bronquial principal permeable. Opacidad de 7 mm en el segmento lateral del lóbulo medio (imagen 196). Dos nódulos calcificados de 3 mm en el segmento lateral del lóbulo medio y uno de 4 mm en el segmento anterior del lóbulo superior izquierdo, benignos. No se observa nódulos sospechosos. Leve enfisema paraseptal. Superficies pleurales y pericardio sin alteraciones. Corazón de tamaño normal. Calcificaciones coronarias. Grandes vasos mediastínicos de trayecto y calibre normales. Ateromatosis cálcica aórtica y de vasos supraaórticos. No se observa linfonodos mediastínicos aumentados de tamaño. Esqueleto torácico sin lesiones traumáticas ni infiltrativas evidentes.
IMPRESIÓN: Mínimo enfisema pulmonar. Ateromatosis cálcica aorto-coronaria y de vasos supraaórticos.